TOMOGRAFÍA COMPUTADA DE TÓRAX

HALLAZGOS:
Árbol traqueo-bronquial principal permeable. Pulmones sin imágenes de condensación. Los múltiples nódulos pulmonares subpleurales y perilinfáticos bilaterales no presentan variaciones significativas en tamaño ni número. No se observa otros nódulos. Persisten finas calcificaciones pulmonares ramificadas de predominio basal, sin variaciones. Superficies pleurales y pericardio sin alteraciones. Corazón de tamaño normal. Grandes vasos mediastínicos de trayecto y calibre normales. No se observa linfonodos mediastínicos aumentados de tamaño. Esqueleto torácico visible sin lesiones traumáticas ni infiltrativas evidentes. Reservorio de quimioterapia pectoral derecho, con catéter con su extremo distal en la vena cava superior.

IMPRESIÓN DIAGNÓSTICA:
Nódulos pulmonares subpleurales de similar distribución y número. Resto del examen sin cambios significativos.